Informe de TC de tórax

Hallazgos:
Se logra adecuado contraste a nivel de arteria pulmonar y ramas segmentarias. Defectos endoluminales hipodensos en la arteria pulmonar derecha que se extienden comprometiendo las arterias para el lóbulo superior derecho, interlobar y múltiples arterias segmentarias para lóbulos superior e inferior ipsilateral. Extensos defectos hipodensos en arteria pulmonar izquierda que se extienden hasta arterias segmentarias para los distintos segmentos de lóbulos superior e inferior ipsilateral. Dilatación de la arteria pulmonar, mide 28 mm a nivel de la bifurcación, con una relación arteria pulmonar/aorta mayor a 1. Cámaras cardiacas derechas no dilatadas, con relación VD/VI menor a 1. Árbol tráqueo-bronquial principal permeable. Banda atelectásica subsegmentaria del lóbulo superior izquierdo, mayor en língula, así como en ambas bases pulmonares. No se identifican focos de condensación. Mosaico de perfusión. Arterias bronquiales no dilatadas. Aorta de calibre y trayecto normales. Tronco vasculares supraaórticos permeables. No se observa derrame pleural ni pericárdico. No se identifican adenopatías mediastínicas. No se observan lesiones óseas traumáticas ni destructivas.

Impresión diagnóstica:
Tromboembolismo pulmonar agudo con compromiso de ambas arterias pulmonares, arterias lobares y segmentarias bilaterales. Dilatación de la arteria pulmonar probablemente determinado por fenómenos de hipertensión pulmonar. No se observa dilatación de cavidades cardíacas derechas.